INFORME DE TC DE TÓRAX
HALLAZGOS: Árbol traqueo-bronquial principal permeable. Pulmones sin imágenes de condensación. En el segmento apical del LSD se identifica un pequeño nódulo sólido de 4mm (Imagen 19). Nódulo de 5 mm paracisural derecho, posiblemente linfonodo. Superficies pleurales y pericardio sin alteraciones. Corazón de tamaño normal. Grandes vasos mediastínicos de trayecto y calibre normales. El tronco de la arteria pulmonar mide 20mm. No se observan linfonodos mediastínicos aumentados de tamaño. Esqueleto torácico sin lesiones de aspecto agresivo.
IMPRESIÓN: Pequeño nódulo pulmonar derecho de naturaleza indeterminada.